Informe de TC de tórax
Hallazgos: Aorta torácica presenta placas ateromatosas mixtas, con una dilatación de su segmento ascendente donde mide hasta 51 x 47 mm. El resto de sus porciones, son de calibre y trayecto conservados. No es evidencia signos de disección ni aneurismas. Tronco de la arteria pulmonar de 40 mm de diámetro. Defecto de llene de la rama arterial para el segmento medial del lóbulo medio, con atelectasia casi completa del segmento. Corazón aumentado de tamaño a expensas de aurícula izquierda. Ateromatosis coronaria. Linfonodos mediastínicos de tamaño normal. Superficies pleurales y pericardio sin alteraciones. Árbol traqueo-bronquial principal permeable. Pulmones adecuadamente insuflados, sin imágenes de condensación ni nódulos sospechosos, con atelectasias subsegmentarias basales. Discreto engrosamiento del intersticio interlobulillar. Calcificaciones de los cartílagos costales. Cambios degenerativos discales torácicos bajos.
Impresión: Defecto de llene que puede estar en contexto de tromboembolismo pulmonar derecho, sin evidencia de sobrecarga ventricular en este protocolo de estudio no dirigido. Correlacionar clínicamente. Dilatación aneurismática de la aorta ascendente, sin signos de complicación actual. Aumento del tamaño cardiaco con dilatación de la aurícula izquierda. Ateromatosis mixta de la aorta torácica. Calcificaciones de arterias coonarias. Discreto engrosamiento del intersticio interlobulillar, considerar signos de congestión.